Hallazgos:
Artefacto por movimiento respiratorio y cardíaco, con adquisición en espiración, lo que degrada la calidad de la imagen. Adecuado contraste de la arteria pulmonar y sus ramas principales. No se observa defectos de llene sugerentes de trombos. Tronco arterial pulmonar de calibre normal. Corazón aumentado tamaño a expensas de las cámaras izquierdas, con aumento de grosor de la pared del VI. No se observa derrame pericárdico. Aorta torácica de calibre conservado, con escasas placas de ateroma parcialmente calcificadas. No se observa adenopatías mediastínicas. Vía aérea principal permeable, con secreciones en el lumen de la tráquea. No se observa focos de condensación. Imagen quística pulmonar en el lóbulo inferior izquierdo de 12 mm, inespecífica. Vidrio esmerilado bibasal, que puede ser de origen hipoventilatorio. Alteración de la densidad ósea, con algunas imágenes osteolíticas en el esqueleto torácico, posiblemente en contexto de enfermedad de base. No se identifica fracturas.

Impresión:
Sin evidencias de tromboembolismo pulmonar. Cardiomegalia e hipertrofia ventricular izquierda. Ateromatosis aórtica.